Informe de TC de tórax
Hallazgos: Extensa lesión lítica de aspecto agresivo, en el cuerpo vertebral de T9 por su aspecto posterolateral derecho, de 26 mm de diámetro, con componente de partes blandas que comprime el canal raquideo. Se identifica la novena arteria intercostal derecha aumentada de calibre, mide hasta 3,4 mm de diámetro, la cual impresiona dar ramas que irrigan a la lesión. Aorta torácica de calibre y trayecto conservados en todos sus segmentos. No se observa signos de hematomas, disección ni aneurismas. Algunas pequeñas placas calcificadas en el arco aórtico, aorta descendente y en el origen de los vasos supraaórticos. Tronco de la arteria pulmonar de 25 mm de diámetro. Corazón de tamaño normal. Calcificaciones en arterias coronarias. Árbol traqueo-bronquial principal permeable. Con algunas secreciones bronquiales. Nódulos pulmonares sólidos de 2 mm en el LSD (imagen 103), de 2 mm en la lingula (imagen 166), de 4 mm en el LII (imagen 243), de 3 mm en el LII (imagen 247) y en el LID de 3 mm (imagen 263, de 4 mm (imagen 270) y 5 mm (imagen 303). Leve enfisema centrolobulillar y un quiste pulmonar de 17 mm.
Impresión: Metástasis vertebral de T9, aparentemente irrigada principalmente por la novena arteria intercostal derecha. Nódulos pulmonares de naturaleza indeterminada. Ateromatosis aorto-coronaria y de vasos supraaórticos. Leve enfisema pulmonar.